Informe de TC de tórax
Descripción de hallazgos: Tráquea y bronquios principales permeables. Ha aparecido una opacidad parenquimatosa peribroncovascular y periférica que compromete el segmento basal posterior del lóbulo inferior izquierdo, asociada a leve disminución de volumen. Persistencia de las opacidades intersticiales subpleurales de los lóbulos inferiores, de leve mayor cuantía a derecha. Aún son visibles algunos tenues micronódulos centrolobulillares bilaterales en vidrio esmerilado, de menor densidad a lo observado último estudio. No han aparecido nódulos pulmonares sólidos. Pleura y pericardio sin alteraciones. Corazón de tamaño normal. Persisten linfonodos mediastínicos aumentados de tamaño, algunos calcificados, sin cambios. Anastomosis esófago enteral, con pequeña herniación al tórax por deslizamiento. No se observa lesiones óseas traumáticas ni de aspecto agresivo. Reservorio de quimioterapia subcutáneo pectoral derecho con extremo de catéter en vena cava superior.
Impresión: Opacidad pulmonar basal izquierda, no presente en estudio previo, pudiera corresponder a foco inflamatorio en evolución. Compromiso pulmonar intersticial pulmonar bibasal, con leve progresión. Resto del estudio sin variaciones significativas.